TC DE TÓRAX
DESCRIPCIÓN DE HALLAZGOS: Árbol traqueo-bronquial principal permeable. La lesión de aspecto neoplásico pulmonar derecha que se controla, que ocupa el LID, con extensión hiliar ha disminuido de tamaño, en particular la extensión del componente periférico, este último mide 25 x 14 mm en su mayores dimensiones en el plano axial versus 40 x 17 mm en examen previo. Similar estenosis de los bronquios segmentarios derechos. También ha aparecido una condensación central de márgenes irregulares en el lóbulo superior derecho, asociada a engrosamiento y estenosis bronquial y han aumentado de tamaño las condensaciones peribroncovasculares pequeñas del lóbulo medio. Han aparecido focos de condensación pequeños de distribución peribroncovascular en el segmento posterior del LSD y en los segmentos basales posterior y lateral de lóbulo inferior derecho. Persiste estenosis de las arterias pulmonares segmentarias para el LM y lóbulo inferior derecho. Nódulos pulmonares bilaterales de distribución aleatoria, menores de 5 mm, la gran mayoría presenta estabilidad con respecto al número y tamaño. Aislado nódulos han aumentado de tamaño, a modo de ejemplo, el de ubicación pericisural periférico del segmento superior del LII (imagen 149), mide 7 mm (previamente 4 mm). Ha aparecido leve derrame pleural derecho. Corazón de tamaño normal. Pericardio fino. Grandes vasos mediastínicos de trayecto y calibre normales. No se observan linfonodos aumentados de tamaño. Lesiones escleróticas multifocales que compromete los cuerpos y elementos posteriores vertebrales, costillas y esternón, han aumentado discretamente de tamaño y numero. No han aparecido fracturas.
IMPRESIÓN: Disminución de tamaño de la masa pulmonar conocida del lóbulo inferior derecho. Nuevos focos de condensación pulmonares derechos, el mayor central en el lóbulo superior derecho, que pueden ser de origen neoplásico. Ha aparecido leve derrame pleural derecho. Aumento de tamaño de un nódulo cisural izquierdo, restantes nódulos pulmonares bilaterales en general estables. Lesiones escleróticas de aspecto secundario del esqueleto axial, de discreto mayor número y tamaño.